Descripción de hallazgos: Traqueomegalia de 29 mm. Tráquea y bronquios principales permeables. Esófago dilatado. Hernia hiatal por deslizamiento. Grandes vasos mediastínicos de trayecto y calibre normal. Tronco de arteria pulmonar mide 27 mm. Arterias segmentarias permeables, sin signos de trombosis. Calcificaciones parietales escasas en aorta. Compromiso pulmonar intersticial difuso, con predominio basal izquierdo, caracterizado por patrón reticular periférico, bronquiectasias por tracción y panalización de distribución heterogénea. Escasas imágenes de vidrio esmerilado asociado a retículo en las mismas zonas. No se observan imágenes de condensación ni nódulos pulmonares de aspecto sospechoso. No hay signos sugerentes de atrapamiento aéreo. No se observa derrame pleural. Múltiples linfonodos mediastínicos e hiliares levemente aumentados de tamaño, hasta 12 mm. Leve cardiomegalia a expensas de cavidades cardiacas derechas. No se observa derrame pericárdico. Esqueleto torácico sin lesiones traumáticas ni destructivas.
Impresión: Examen sin evidencias de tromboembolismo pulmonar. Enfermedad pulmonar intersticial difusa, con elementos de fibrosis, compatible con patrón UIP. Cardiomegalia leve, a expensas de cámaras cardiacas derechas. Leve ateromatosis aortica.